Informe de TC de tórax

Antecedentes clínicos:
Síndrome coronario agudo. Hematoma de arteria DA proximal.

Descripción de hallazgos:
Retornos venosos pulmonares y sistémicos normales. Corazón de tamaño normal. Grosor ventricular izquierdo conservado. El nacimiento de las arterias coronarias es normal. Stent en arteria DA. Enfermedad aterosclerótica coronaria en los tres territorios. Raíz aórtica de morfología conservada con leve dilatación. Su diámetro máximo es de 40 mm. La pared de la raíz aórtica es normal. La medidas de la aorta son las siguientes: Anillo valvular: 23 mm. Región sinusal: 40 mm. Unión sinotubular: 22 mm. Aorta ascendente: 34 mm. Cayado aórtico. 33 mm. Aorta descendente: 29 mm. Tronco de la arteria pulmonar de diámetro límite normal superior (29,7 mm). Tráquea y bronquios permeables. Parénquima pulmonar sin focos de condensación ni nódulos sospechosos. No se observa derrame pleural. No se observan lesiones óseas.

Impresión:
Aterosclerosis coronaria. Leve dilatación de la raíz aórtica.